TC DE TÓRAX
HALLAZGOS: Vía aérea central permeable. No se identifican imágenes de condensación ni nódulos pulmonares sospechosos. Bandas atelectásicas basales derechas. No se observa derrame pleural ni neumotórax. Pericardio sin alteraciones. Grandes vasos mediastínicos de trayecto y calibre normal. Corazón de tamaño normal. No se observan adenopatías mediastínicas. Fractura de aspecto reciente del séptimo arco costal derecho sin desplazamientos significativos y una dudosa fractura de la apófisis espinosa de T3, está última de bordes escleróticos de aspecto secuelar.
IMPRESIÓN DIAGNÓSTICA: Fractura costal derecha.